TC de tórax
Hallazgos: Examen técnicamente adecuado, con buena opacificación de la arteria pulmonar y sus ramas. No se observa defectos de llene sugerentes de trombos. Grandes vasos mediastínicos de trayecto normal. Origen común de ACC izquierda y braquiocefálica derecha como variante. Tronco de la arteria pulmonar mide 28 mm. Cámaras cardíacas de tamaño conservado, con relación VD/VI < a 1. No se observa derrame pericárdico. Superficies pleurales sin alteraciones. Adenopatías subcarinales e hiliares bilaterales de hasta 11 mm. Vía aérea central permeable. Extensas opacidades parcheadas en vidrio esmerilado de distribución predominantemente periférica, algunos de ellos con tenue engrosamiento septal, que comprometen todos los segmentos pulmonares. Se asocian a pequeños focos de condensación periféricos, en mayor medida en ambos lóbulos inferiores. No se observa lesiones óseas de aspecto agresivo. Incidentalmente se observa disminución de la densidad hepática.
Impresión: Sin evidencia de tromboembolismo pulmonar. Hallazgos pulmonares altamente sugerentes de neumonía por COVID-19. Adenopatías hiliares y mediastínicas, de aspecto reactivo. Esteatosis hepática difusa.